TOMOGRAFÍA COMPUTADA DE TÓRAX

HALLAZGOS:
Aorta de configuración y calibre normal. Ateromatosis cálcica. Dilatación auricular y ventricular izquierda. La aurícula derecha también se observa aumentada de tamaño. Ateromatosis de arterias coronarias. En la pared posterior de la aurícula izquierda, inmediatamente caudal a la vena pulmonar inferior se observa una lesión sólida lobulada con proyecciones de aspecto papilar, con amplia base en la pared que mide 3.0 x 2,3 cm. Esta lesión se proyecta hacia la aurícula izquierda e impresiona no invadir la pared auricular. No se observa derrame pericárdico. Sin uso de contraste endovenoso esta lesión presenta una densidad de 30 UH y en fase precoz arterial 90 UH que disminuye en fase tardía permaneciendo hipodenso al comparar con las cámaras cardíacas y estructuras vasculares. No se observan calcificaciones en la lesión descrita. Ateromatosis de arterias coronarias. Linfonodos mediastínicos levemente aumentados de tamaño, homogéneos, el mayor de ellos paratraqueal de 1,2 cm. de diámetro. Linfonodos subcarinales calcificados. Derrame pleural bilateral mayor a derecha asociado a condensación subpleural. No se observan nódulos pulmonares. Imagen cálcica en el lúmen vesicular compatible con cálculo. Aumento de diámetro de la vena cava inferior.

IMPRESIÓN DIAGNÓSTICA:
Lesión focal sólida en la aurícula izquierda que plantean el diagnóstico diferencial entre un mixoma auricular y un sarcoma, lo que no puede ser definido con exactitud en este examen, dado que no presenta la localización típica de un mixoma (adyacente a la fosa oval), pero tampoco muestra signos típicos de agresividad de un sarcoma. Cardiomegalia. Ateromatosis aórtica y de arterias coronarias. Derrame pleural bilateral mayor a aderecha asociado a condensación subpleural. Coleltiasis. Aplastamientos vertebrales con aspecto de ser secundarios a osteopenia.